TC de tórax
Hallazgos: Árbol tráqueo - bronquial principal permeable. No se observan imágenes de condensación. Atelectasia subsegmentarias en lóbulos inferiores de aspecto posicional. Nódulo subpleural de 3 mm en LID (imagen 120). Nódulo de 5 mm en el LII (imagen 106). Superficies pleurales y pericardio sin alteraciones. Corazón de tamaño normal. Grandes vasos mediastínicos de trayecto y calibre conservado. No se observa linfonodos mediastínicos aumentados de tamaño. Esqueleto torácico sin lesiones destructivas. Hernia hiatal con ascenso del fondo gástrico a nivel de la carina.
Impresión: Nódulos pulmonares de carácter indeterminado. Hernia hiatal.